TC DE TÓRAX
HALLAZGOS: Nódulo de 16 mm de diámetro en el segmento apical del lóbulo superior derecho de contorno discretamente irregular y con algunas pequeñas imágenes radiolúcidas en su espesor. Adenopatía de 2 cm de diámetro y otra de 16 mm de diámetro en el hilio derecho. No se observa linfonodos mediastínicos aumentados de tamaño. Las estructuras vasculares mediastínicas no presentan alteraciones, salvo algunas placas calcificadas en las paredes aórticas. Cámaras cardiacas de tamaño normal. No se observa derrame pleural ni derrame pericárdico.
IMPRESIÓN: Nódulo sólido de aspecto neoplásico en el lóbulo superior derecho. Adenopatías hiliares ipsilaterales.